Informe de TC de tórax

Hallazgos:
Árbol traqueo-bronquial principal permeable. Pequeñas impactaciones mucosas en la vía aérea periférica. Pulmones adecuadamente insuflados, con cisura accesoria inferior, sin imágenes de condensación ni nódulos sospechosos. Leve enfisema pulmonar centroacinar. Superficies pleurales y pericardio sin lesiones. Corazón de tamaño normal. Calcificaciones en arterias coronarias. Grandes vasos mediastínicos de trayecto y calibre normal. No se observa adenopatías. No se observa lesiones óseas traumáticas ni destructivas del esqueleto torácico. Leves cambios degenerativos de la columna dorsal. Quiste renal simple izquierdo de 23 mm

Impresión:
Leve enfisema pulmonar. Ateromatosis coronaria. Quiste renal simple izquierdo.